TC de tórax

Hallazgos:
Examen técnicamente adecuado, con buena opacificación de la arteria pulmonar y sus ramas. No se observan defectos de llene endovasculares en el árbol arterial pulmonar compatibles con trombos. Tronco de la arteria pulmonar de 22 mm de diámetro. Relación VD / VI menor a 1. Ambos valores en rango normal. Grandes vasos mediastínicos sin alteraciones. No se observan linfonodos mediastínicos aumentados de tamaño. Corazón de tamaño normal. Superficies pleurales y pericardio sin alteraciones. Árbol tráqueo bronquial principal permeables. Pulmones adecuadamente insuflados, sin imágenes de condensación, ni nódulos. Esqueleto torácico sin lesiones. En los cortes visualizados de abdomen se observa un pequeño nódulo peri esplénico de 8,6 mm, que realza con contraste, de similar tamaño que en examen previo.

Impresión:
Examen sin hallazgos patológicos.